Hallazgos:
Arbol tráqueo bronquial principal permeable. Algunos quistes pulmonares aislados de hasta 8 mm. No se observan imágenes de condensación. Pequeño nódulo de 3 mm en segmento basal lateral del lóbulo inferior derecho. Atelectasia subsegmentaria lingular. Superficies pleurales y pericardio sin alteraciones. Corazón de tamaño normal. Calcificaciones en arterias coronarias. Aorta con algunas placas ateromatosas parietales calcificadas a nivel del arco aórtico, de calibre y trayecto normal. El resto de los grandes vasos mediastínicos de trayecto y calibre normal. El tronco de la arteria pulmonar mide 25 mm de diámetro. Pequeña hernia diafragmática posterior derecha con contenido adiposo. No se observan linfonodos mediastínicos aumentados de tamaño. Cambios degenerativos en columna dorsal. Pequeño granuloma hepático calcificado.

Impresión diagnóstica:
Ateromatosis cálcica aortocoronaria. Resto del examen sin hallazgos significativos.